TC de tórax
Hallazgos: Se compara con tomografía de abril del 2010. Compromiso pulmonar cortical y predominante en las bases, caracterizado por densidades reticulares intralobulillares con bronquiolectasias por tracción. No presenta cambios con respecto a control previo. Pequeñas formaciones quísticas corticales en ambos lobulos inferiores sin variaciones. No hay focos de condensación, signos de atrapamiento aéreo ni nódulos centrolobulillares. Granuloma calcificado en el pulmón derecho. Grandes vasos de configuración y calibre normal. Ateromatosis aórtica. Corazón de tamaño normal.
Impresión: Control de enfermedad pulmonar difusa con elementos de fibrosis, compatible con UIP o NSIP fibrosa, sin variaciones con respecto a estudios previos.